Tomografía computada de tórax
Hallazgos: Árbol traqueo-bronquial principal permeable. No s eoberva imágenes de condensación ni nódulos sospechosos. Pequeñas imágenes de impactación mucosa bronquial. Nódulo calcificado de 3 mm en el segmento basal posterior del lóbulo inferior izquierdo (imagen 239), sin cambios. Superficies pleurales y pericardio sin alteraciones. Corazón de tamaño normal. Grandes vasos mediastínicos de trayecto y calibre normales. Ateromatosis calcificada del arco aórtico. No se observan linfonodos mediastínicos aumentados de tamaño. Esqueleto torácico sin lesiones traumáticas ni infiltrativas evidentes. Reservorio de quimioterapia en región pectoral superior izquierda, con catéter en situación extravascular, interrumpido a nivel clavicular, fragmento en aurícula y ventrículo derecho.
Impresión: Examen sin evidencia de diseminación intratorácica de primario conocido. Ateromatosis calcificada aórtica. Reservorio subcutáneo con catéter interrumpido, extremo a nivel extravascular. Fragmento de catéter en cavidades derechas.